TC de tórax

Hallazgos:
Vía aérea principal permeable. No se observa imágenes de condensación. Pequeños nódulos pulmonares bilaterales menores de 4 mm., sin cambios. No se observa derrame pleural ni neumotórax. Grandes vasos mediastínicos de trayecto y calibre normales. Corazón de tamaño normal. Calcificaciones en arterias coronarias. No se observa linfonodos mediastínicos ni hiliares aumentados de tamaño. Reservorio de quimioterapia subcutáneo izquierdo con catéter con extremo en cava superior. Puente óseo entre los arcos costales posteriores sexto y séptimo derecho. Imagen esclerótica en la cabeza humeral derecha, sin cambios.

Impresión:
Pequeños nódulos pulmonares bilaterales sin cambios. Ateromatosis cálcica aórtica y de arterias coronarias.